INFORME DE TC DE TÓRAX

HALLAZGOS:
Examen técnicamente adecuado, con buena opacificación de la arteria pulmonar y sus ramas. No se observan defectos de llene en la circulación arterial pulmonar compatibles con trombos. Tronco de la arteria pulmonar de 29 mm de diámetro. Corazón levemente aumentado de tamaño a expensas de cámaras izquierdas, con relación VD/VI < 1. No se observa derrame pericárdico. Ateromatosis coronaria calcificada. Grandes vasos mediastínicos de calibre normal. Ateromatosis calcificada aórtica y de vasos supraaórticos. Múltiples adenopatías mediastínicas de hasta 12 mm, las de mayor tamaño subcarinales. Vía aérea principal permeable. Engrosamiento bronquial difuso bilateral y algunas imágenes de impactación mucosa en bronquios subsegmentarios distales. Tenue vidrio esmerilado difuso asociado a múltiples opacidades nodulares centrolobulillares con patrón de árbol en brote en los segmentos basales izquierdos. También se observan escasos nódulos centrolobulillares en el lóbulo medio y en lóbulo superior izquierdo, de predominio en la língula. Imágenes quísticas basales izquierdas de hasta 17 mm. No se identifican imágenes de condensación ni nódulos pulmonares sospechosos. No se observa derrame pleural. Esqueleto torácico sin lesiones de aspecto infiltrativo.

IMPRESIÓN:
Examen sin evidencia de tromboembolismo pulmonar. Cardiomegalia a expensas de cavidades izquierdas. Ateromatosis calcificada aortocoronaria y de vasos supraaórticos. Nódulos centrolobulillares bilaterales en árbol en brote asociados a engrosamiento bronquial difuso bilateral, compatible con bronquiolitis inflamatoria-infecciosa. Adenopatías mediastínicas, de aspecto reactivo.